TC DE TÓRAX

HALLAZGOS:
Árbol traqueo-bronquial principal permeable. No se observan nódulos pulmonares sospechosos ni han aparecido nuevos nódulos. Persisten sin cambios los nódulos sólidos en lóbulo superior derecho y língula que miden 3 y 5 mm respectivamente (imagen 90 y 157), los cuales incluso no han variado respecto a estudio de marzo de 2015. Quiste aéreo enfisematoso basal posterior izquierdo, sin cambios. Superficies pleurales y pericardio sin alteraciones. Corazón de tamaño normal. Grandes vasos mediastínicos de trayecto y calibre normales. Leve ateromatosis cálcica aórtica. No se observa linfonodos mediastínicos aumentados de tamaño. Esqueleto torácico sin lesiones traumáticas ni infiltrativas evidentes. hernia hiatal paraesofágica con ascenso del fondo y parte del cuerpo gástrico. Pequeña calcificación en mama derecha, sin cambios.

IMPRESIÓN:
Pequeños nódulos pulmonares sin cambios respecto a serie de estudios previos disponibles desde el 2015. Hernia hiatal. Leve ateromatosis aórtica.